TC de tórax

Hallazgos:
Tráquea y bronquios principales permeables. No se observan focos de condensación pulmonar. Nódulo de 2 mm calcificado en el segmento basal lateral del LID (Imagen 148), benigno. No se observan otros nódulos pulmonares mayores de 3 mm. Atelectasia retráctil apical derecha, con presencia de calcificaciones en su interior. Leve enfisema centrolobulillar, mayor en lóbulos superiores. Superficie pleural y pericárdica sin alteraciones. Corazón de tamaño normal. Grandes vasos mediastínicos de trayecto y calibre normales. Ateromatosis aortica. No se identifican linfonodos mediastínicos ni hiliares mayores de 10 mm. Espondilosis dorsal. No se observan lesiones óseas infiltrativas. En las imágenes de abdomen superior se observa una imagen hipodensa hepática y aparente dilatación de la porción visible conducto de Wirsung.

Impresión diagnóstica:
Sin evidencia de diseminación torácica. Cicatriz pulmonar del lóbulo superior derecho. Leve enfisema pulmonar. Mínima ateromatosis aortica. Dilatación del conducto de Wirsung, imagen hipodensa hepática, no caracterizables en este estudio.